TC de tórax
Descripción de hallazgos: Examen de interpretación limitada por hipoinsuflación y abundante artefacto de movimiento respiratorio. Árbol traqueo-bronquial principal permeable. Opacidades en vidrio esmerilado y atelectasias subsegmentarias en los segmentos basales medial y posterior del LII. No se identifican nódulos pulmonares mayores a 3 mm. Corazón de tamaño normal. Derrame pericardico de leve cuantía. Grandes vasos mediastínicos de trayecto y calibre normales. Calcificaciones parietales aortocoronarias. Catéter venoso central izquierdo con extremo distal posicionado en vena cava superior. No se observan linfonodos mediastínicos aumentados de tamaño. No se observa derrame pleural. Esqueleto torácico sin lesiones destructivas.
Impresión: Tenue vidrio esmerilado en el lóbulo inferior izquierdo, que pudiera ser de origen inflamatorio. Leve derrame pericárdico. Ateromatosis calcificada aorto-coronaria.